Hallazgos:
Arbol tráqueo bronquial principal permeable. No se observa foco de condensación, ni nódulos pulmonares mayor a 3 mm. Gruesa banda atelectásica lóbulo inferior izquierdo. Elementos de reticulado y bronquiolectasias ubicado en segmento superior del lóbulo inferior derecho, en relación a osteofitos. Superficies pleurales y pericárdicas sin alteraciones. Silueta cardíaca de tamaño conservado. Grandes vasos mediastínicos son de tamaño y trayecto conservado. La aorta ascendente mide 39 mm., la aorta descendente 24 mm. y los troncos de la arteria pulmonar mide 27 mm. Presenta calcificaciones ateromatosa aórtica y en vasos de arterias coronarias. Linfonodos mediastínicos menores a 10 mm. Cuerpos vertebrales presentan cambios degenerativos. Tiroides heterogénea.

Impresión diagnóstica:
Banda atelectásica en el lóbulo inferior izquierdo. Ateromatosis aórtica y coronaria.